HALLAZGOS:
Árbol traqueobronquial principal permeable. No se observan foco de condensación. Cambios fibróticos corticales adyacentes a proliferaciones osteofíticas de la columna dorsal en el lóbulo inferior derecho. Opacidad nodular de 4 mm en el segmento posterior del lóbulo superior izquierdo (imagen 91) y nódulo sólido 4 mm en el segmento anterior del lóbulo superior derecho (imagen 93), ambos sin cambios respecto previo. No han aparecido nuevos nódulos. Superficies pleurales sin alteraciones. Corazón de tamaño normal con leve dilatación de la aurícula izquierda sin cambios. No observa derrame pericárdico. Grandes vasos mediastínicos de calibre y trayecto normales. Placas de ateroma calcificadas en el arco aórtico. Adenopatías cervicales inferiores izquierdas de hasta 17 mm, no presente en estudio previo. Linfonodos retrocrurales derechos levemente aumentados de tamaño hasta 6 mm, sin cambios significativos. Reservorio de quimioterapia subcutáneo en la región pectoral izquierda con catéter cuyo extremo distal se encuentra insinuado en vena cava superior. No se observa lesiones óseas traumáticas ni destructivas. Espondilosis dorsal con formación de puentes óseos.

IMPRESIÓN DIAGNÓSTICA:
Adenopatías cervicales inferiores izquierdas, no presente en estudio previo. Opacidad nodular del lóbulo superior izquierdo y nódulo sólido del lóbulo superior derecho, estables. Resto del estudio sin cambios significativos a consignar.